Informe de TC de tórax

Descripción de hallazgos:
Tráquea y bronquios fuentes permeables, de calibre conservado. Cicatriz en el segmento anterior del lóbulo superior derecho con bronquiectasias arrosariadas y cilíndricas. Engrosamiento pleural apical derecho. Enfisema pulmonar paraseptal y centrolobulillar más evidente en el pulmón derecho. Opacidades reticulares finas periféricas en el lóbulo inferior derecho. En los segmentos posteriores y basales derechos se identifica bronquiectasias por tracción y quistes de panal de abeja. En el resto del parénquima no se observan signos de un compromiso intersticial o fibrosis. No se observa imagen de condensación, nódulos, derrame pleural ni neumotórax. No se observan linfonodos mediastínicos mayores de 10 mm. Corazón de tamaño normal. Sin derrame pericárdico. Ateromatosis calcificada en arterias coronarias y aorta. Grandes vasos mediastínicos de trayecto y calibre normal. El tronco de la arteria pulmonar mide 21 mm. Esqueleto torácico sin lesiones infiltrativas. Discopatía degenerativa de columna dorsal. Engrosamiento nodular de la glándula suprarrenal izquierda, inespecífico. Colelitiasis.

Impresión:
Examen sin hallazgos sugerentes de diseminación en el tórax. Cicatriz parenquimatosa en el lóbulo superior derecho con bronquiectasias asociadas. Signos de fibrosis en el lóbulo inferior derecho, posiblemente secuelar. Parece menos probable que corresponda a una neumopatía intersticial asimétrica. Se recomienda controlar. Enfisema pulmonar leve a moderado. Ateromatosis aortocoronaria.